Informe de TC de tórax

Descripción de hallazgos:
Árbol traqueo-bronquial principal permeable. Distorsión de la arquitectura pulmonar, de predominio en ambas bases pulmonares caracterizado por retículo subpleural asociado a escaso vidrio esmerilado, y bronquiectasias cilíndricas por tracción. No se observa panal. No se observan focos de condensación ni nódulos sospechosos. Superficies pleurales y pericardio sin alteraciones. No se observa derrame pleural. Corazón de tamaño normal. Tenues placas calcificadas en las arterias coronarias. Grandes vasos mediastínicos de trayecto y calibre normales. Adenopatías prevasculares de hasta 11 mm, paratraqueales inferiores derechas de hasta 10 mm, y periesofágicas de hasta 14 mm, todas ellas medidas en sus diámetros menores. Esqueleto torácico sin lesiones.

Impresión diagnóstica:
Enfermedad pulmonar difusa con elementos de fibrosis, con patrón de posible UIP. Se sugiere comparar con exámenes anteriores. Adenopatías mediastínicas.